INFORME DE TC DE TÓRAX
HALLAZGOS: Tráquea y bronquios principales permeables. Bronquiectasias en ambos lóbulos superiores y lóbulo medio, estas últimas en relación a atelectasia cicatricial segmentaria. Foco de condensación periférico en el segmento apical de lóbulo superior derecho, lóbulo medio y segmentos basales del lóbulo inferior derecho . Extensa condensación con componente atelectásico en el lóbulo inferior izquierdo. Pequeñas densidades centrolobulillares con morfología en árbol en brote en el lóbulo medio. Derrame pleural izquierdo de moderada cuantía. No se observa engrosamiento ni realce de las hojas pleurales. Grandes vasos mediastínicos de calibre normal. No se observa linfonodos mediastínicos aumentada tamaño. Corazón de tamaño normal. Pericardio fino.
IMPRESIÓN DIAGNÓSTICA: Imágenes compatibles con neumonía multifocal. Derrame pleural izquierdo de moderada cuantía, sin signos en imágenes que sugieran empiema.